Descripción de hallazgos: Adecuado contraste de la arteria pulmonar y sus ramas, no se observaron defectos de llenado que sugieran trombos. Tronco arterial pulmonar de calibre normal. Corazón de tamaño normal, escasa cantidad de líquido pericárdico. Derrame pleural laminar bilateral mayor a izquierda. Aorta torácica permeable y de calibre normal. Leve aumento difuso de tamaño de la glándula tiroides. Catéter central periférico izquierdo con extremo distal insinuado en vena cava superior, con un loop a nivel de la confluencia yugulo - subclavia izquierda. No se observaron adenopatías. Vía aérea principal permeable. Imágenes de condensación y vidrio esmerilado periféricas y peribroncovasculares en lóbulos superiores, en el lóbulo medio y lóbulos inferiores se observa vidrio esmerilado parcheado. Atelectasia parcial de los lóbulos inferiores, mayor a izquierda. Sin lesiones óseas de carácter agresivo. Pequeñas lesiónes focales hepáticas hipodensas de hasta 10 mm en el lóbulo derecho.
Impresión: Sin evidencias de tromboembolismo pulmonar. Neumonía multifocal bilateral con patrón altamente sugerente de covid 19. Derrame pleural laminar bilateral. Atelectasias bibasales. Bocio difuso.